Descripción de hallazgos: Tráquea y bronquios permeables, de calibre conservado Escasas imágenes de enfisema paraseptal apical. Leves cambios cicatriciales superiores izquierdos. No se observan focos de condensación ni nódulos sospechosos. Granuloma calcificado superior izquierdo. No se observa derrame pleural. Aorta torácica y arteria pulmonar de calibre conservado. Placas de ateroma en la pared aórtica. Corazón de tamaño normal. No se observan adenopatías hiliares o mediastínicas. Estructura ósea sin lesiones destructivas o infiltrativas.
Impresión: Leve enfisema pulmonar. Aterosclerosis aórtica.